Descripción de hallazgos: Árbol traqueo bronquial principal permeable. No se identifica focos de condensación. Bandas atelectásicas basales izquierdas. Nódulo pulmonar de 4 mm en el segmento apical del lóbulo superior derecho (imagen 49), sin variaciones desde 2013. Nódulo paracisural derecho, de morfología poligonal, el cual mide 4 mm, presente en estudio previo, sin cambios, con aspecto de linfonodo intrapulmonar. Nódulo calcificado en el segmento basal posterior del lóbulo inferior derecho, de 2 mm, benigno. No se observa derrame pleural. Corazón de tamaño conservado. Grandes vasos mediastínicos de trayecto y calibre conservado. Placas de ateroma parcialmente calcificadas parietales aórticas. No se identifica linfonodos mayores a 10 mm en mediastino. No se identifica lesiones óseas traumáticas ni destructivas en esqueleto torácico.
Impresión diagnóstica: Examen sin cambios significativos desde 2013.